Descripción de hallazgos: Vía aérea principal permeable. No se observan imágenes de condensación. Bandas atelectásicas en los lóbulos inferiores. Opacidad triangular alargada subpleural de 6 mm a derecha. No se observa derrame pleural ni neumotórax. Grandes vasos mediastínicos de calibre normal y permeables. Corazón de tamaño normal. Calcificaciones en arterias coronarias. Linfonodos mediastínicos de tamaño normal. Pequeña hernia hiatal por deslizamiento. Fracturas costales de aspecto antiguo del 6º, 7º y 8º arcos costales izquierdos.
Impresión: Bandas atelectásicas en los lóbulos inferiores. Ateromatosis de arterias coronarias.